TC de tórax
Hallazgos: Se confirma configuración tipo pectus excavatum con incurvación posterior del tercio distal del esternón, disminución del diámetro anteroposterior efectivo a este nivel, alcanzando un índice de Haller de aproximadamente 3,1. La incurvación del esternón determina impronta de éste en la pared libre del VD. El corazón y los grandes vasos del mediastino son de calibre normal. No observo anomalías costales. La tráquea y bronquios principales se ven permeables. Parénquima pulmonar adecuadamente expandido, sin focos de condensación ni nódulos pulmonares.
Impresión: Pectus excavatum